Informe de TC de tórax

Antecedentes clínicos:
Cáncer de próstata, etapificación.

Hallazgos:
Vía aérea principal permeable. No se observa focos de condensación ni nódulos pulmonares. Leve enfisema pulmonar centrolobulillar. Engrosamientos pleuroparenquimatosos apicales bilaterales, inespecíficos. No se identificó derrame pleural ni adenopatías. Pequeñas hernias diafragmáticas posteriores bilaterales con contenido adiposo, sin signos de complicación. Grandes vasos mediastínicos permeables, con dilatación leve del arco aórtico distal. Placas de ateroma calcificadas y no calcificadas parietales aórticas, mayor compromiso de la porción descendente. Corazón de tamaño conservado, no se observa derrame pericárdico. Muy pequeño foco esclerótico en el séptimo arco costal lateral derecho, con aspecto de foco de enostosis.

Impresión:
Enfisema pulmonar. Ateromatosis aórtica.